Tomografía computada de tórax

Hallazgos:
Tráquea y bronquios principales permeables. Masa pulmonar de 3 x 4.4 x 2.3 cm ubicada en el segmento lateral del lóbulo medio, de contornos espiculadas. Se asocia a atelectasia segmentaria. Al comparar con exámenes previos no ha variado significativamente de tamaño. Adenopatías calcificadas en hilio derecho. Nódulo pulmonar densamente calcificado en la periferia del lóbulo superior derecho, de 3 mm, no observo otros nódulos pulmonares. No observo derrame pleural. La aorta y la arteria pulmonar son de calibre normal, la aorta se ve elongada y con ateromatosis parcialmente calcificada parietal. Corazón de tamaño normal. No hay alteraciones en el pericardio.

Impresión diagnóstica:
Control de masa pulmonar del lóbulo medio asociada a atelectasia lobar, que no ha variado significativamente respecto a control previo. Ateromatosis aórtica.